TC de tórax
Hallazgos: Árbol tráqueo-bronquial principal permeable. Grandes vasos mediastínicos de trayecto y calibre normal. Pulmones bien insuflados, sin imágenes de condensación. Disminución significativa de tamaño de nódulos ubicados en segmento superior y basal posterior del lóbulo inferior izquierdo, en el presente control miden menos de 1 mm. Nódulos de segmentos lateral y medial del lóbulo medio derecho sin cambios significativos con respecto a examen previo. No se demostró nuevos nódulos. No se observan signos de derrame pleural ni neumotórax. Cámaras cardiacas de tamaño normal.
Impresión: Disminución significativa de tamaño de nódulos del lóbulo inferior izquierdo. Nódulo de segmentos lateral y medial del lóbulo medio derecho sin cambios con respecto a examen previo.